Informe de TC de tórax

Hallazgos:
Árbol traqueo bronquial principal permeable. No se observa imágenes de condensación. Nódulo de 6 mm en segmento lingular del lóbulo superior izquierdo (imagen 149), sin cambios en estudio previo. Superficies pleurales y pericardio sin alteraciones. Corazón de tamaño normal. Grandes vasos mediastínicos de trayecto y calibre normal. No se observan linfonodos mediastínicos aumentados de tamaño. Esqueleto torácico sin lesiones traumáticas ni destructivas.

Impresión:
Nódulo pulmonar izquierdo de naturaleza indeterminada, sin cambios respecto estudio previo.